Descripción de hallazgos: Árbol traqueo-bronquial principal permeable. No se observan imágenes de condensación ni nódulos pulmonares mayores de 4 mm. Finas bandas atelectásicas bibasales, sin cambios. No se observa derrame pleural. Corazón de tamaño normal. No se observa derrame pericárdico. Calcificaciones parietales de arterias coronarias. Leve dilatación de aorta ascendente de hasta 42 mm, sin cambios respecto a examen previo. Resto de los grandes vasos mediastínicos son de trayecto y calibre normales. No se observa linfonodos mediastínicos mayores de 10 mm. Nódulo tiroideo izquierdo sin cambios significativos. Cambios degenerativos de columna dorsal.
Impresión: Examen sin evidencias de diseminación intratorácica de primario conocido. Leve dilatación de aorta ascendente sin cambios. Ateromatosis coronaria. Nódulo tiroideo izquierdo sin cambios.